Tomografía computada de tórax

Hallazgos:
Árbol traqueo-bronquial principal permeable. No se identifican focos de condensación ni nódulos sospechosos de malignidad. No se observa derrame pleural. Leve cantidad de líquido pericárdico. Corazón de tamaño normal. Escasas calcificaciones coronarias. Grandes vasos mediastínicos de trayecto y calibre normales. Escasas calcificaciones parietales del arco aórtico. No se identifican adenopatías mediastínicas. Esqueleto torácico sin lesiones traumáticas ni destructivas. Severa espondilosis de los segmentos visibles de la columna cervical y dorsolumbar.

Impresión:
Examen negativo para neumonía Covid 19. Leve derrame pericárdico. Leve ateromatosis aortocoronaria. Espondilosis de columna.